Hallazgos: Cambios postquirúrgicos de esófago-colo anastomosis con ascenso de un asa de colon al mediastino anterior, en situación retroesternal. Aproximadamente a nivel cervical infrahioideo y por sobre el manubrio esternal, en relación a la anastomosis esófago-colónica, se identifica un trayecto fistuloso con salida de contraste hacia la superficie cutánea. Asocia aumento de la atenuación del tejido adiposo adyacente de aspecto inflamatorio, no identificando colecciones adyacentes. Linfonodo de 6 mm en el mediastino anterior a derecha. Árbol traqueobronquial principal permeable. Atelectasias subsegmentarias en segmentos basales posteriores y segmento medial del lóbulo medio. No se observan focos de condensación ni han aparecido nódulos pulmonares de aspecto sospechoso. Trazas de enfisema centrolobulillar, sin cambios. Derrame pleural derecho leve, de densidad líquida, con realce liso de la pleura. Aorta y el tronco de la arteria pulmonar de calibre habitual. Placas ateromatosas mixtas de vasos supraaórticos y aorta. Trombo parcial de aspecto reciente de la vena yugular derecha. Catéter venoso central subclavio derecho de inserción periférica, con extremo distal en vena cava superior. La carótida común izquierda nace del tronco arterioso braquiocefálico como variante anatómica. Reservorio de quimioterapia en hemitórax izquierdo con catéter central con extremo distal en vena yugular izquierda. Escasa representación de las venas yugular y subclavia izquierdas, sugerente de trombosis antigua parcial. Vía venosa subclavia derecha con extremo distal en vena cava superior. Corazón de tamaño normal, con mínimo líquido pericárdico. Linfonodos periesofágicos sin cambios. Esqueleto óseo torácico sin lesiones de aspecto agresivo.
Impresión: Esófago colo-anastomosis con signos de complicación caracterizados por filtración de la anastomosis con trayecto fistuloso hacia la superficie cutánea. Leve derrame pleural derecho. Trombosis yugular derecha de aspecto agudo. Resto del estudio sin nuevos hallazgos.